TC DE TÓRAX

DESCRIPCIÓN DE HALLAZGOS:
Examen técnicamente adecuado, con buena opacificación de la arteria pulmonar y de sus ramas. No se observan defectos de llene en el árbol arterial pulmonar compatible con trombos. El tronco de la arteria pulmonar mide 28 mm de diámetro. Cámaras cardíacas de tamaño conservado, con relación VD/VI menor a 1. Grandes vasos mediastínicos sin alteraciones. No se observan linfonodos mediastínicos aumentados de tamaño. Superficies pleurales y pericardio sin alteraciones. Árbol traqueobronquial principal permeable. Pequeños divertículos traqueales en su tercio superior de hasta 5 mm. Pulmones sin imágenes de condensación ni nódulos sospechosos mayores de 3 mm. Finas bandas atelectásicas en el lóbulo medio y basales izquierdas. Esqueleto torácico sin lesiones de aspecto agresivo evidentes. Imagen esclerótica en cabeza humeral izquierda, con densidad mayor de 1250 UH, que puede corresponder a un foco de enostosis. Reservorio de quimioterapia en hemitórax izquierdo con catéter con extremo distal en la confluencia de la vena braquiocefálica con la cava superior. Tiroides aumentada de tamaño, con algunos pequeños nódulos hipodensos.

IMPRESIÓN:
Examen sin evidencias de tromboembolismo pulmonar. Bocio nodular.